Informe de TC de tórax

Descripción de hallazgos:
Árbol traqueo-bronquial principal permeable. Persisten de similar extensión las atelectasias parciales de lóbulos medio, inferior derecho e inferior izquierdo. Moderado derrame pleural izquierdo, de mayor cuantìa que en examen previo, con densidad de agua. Superficie pleural lisa. Moderado hidroneumotórax derecho, de menor cuantía en examen previo. Tras el uso de contraste oral, se evidencia una fístula entre el lumen de la endoprótesis del estómago ascendido al tórax y el espacio pleural derecho, a nivel de los cuerpos vertebrales de D6-D7, en relación al cabo de sutura proximal. Se ha instalado un tubo de drenaje multipropósito derecho, con extremo distal en espacio pleural posteroinferior. Otro tubo de drenaje derecho conocido, con extremo distal en espacio pleural superior derecho, sin cambios. Corazón de tamaño normal. No se observa derrame pericárdico. Grandes vasos mediastínicos permeables y de calibre conservado. Catéter yugular derecho con extremo distal en vena cava superior. Linfonodos mediastínicos de tamaño normal. Linfonodos hiliares derechos levemente aumentados de tamaño. No se observa colecciones mediastínicas. Esqueleto torácico sin lesiones infiltrativas. Resolución casi completa del enfisema de partes blandas de la pared torácica. Sonda enteral avanzada a abdomen.

Impresión:
Moderado hidroneumotórax derecho en disminución, con fístula gastro-pleural derecha, según lo descrito. Moderado derrame pleural izquierdo, de leve mayor cuantía. Atelectasias bilaterales. Resto sin cambios significativos.